TC de tórax
Descripción de hallazgos: Persiste una disección aórtica, que compromete desde el istmo, donde existe una gran comunicación interlumen de 16 mm., y hasta la arteria ilíaca común izquierda. Respecto al estudio previo ha aumentado dilatación del lumen a nivel del istmo aórtico, donde se alcanza un diámetro máximo de 4.8 cm. La aorta ascendente de características normales, sus diámetros son : Anillo 2.8, senos de Valsalva 3.8, unión union sinotubular 2.3 cm. Respecto a la aorta descendente esta tiene un diámetro de 3.8 cm. en el tercio medio, 3 cm. en la unión tóraco-abdominal, y en el segmento infrarrenal 2.9 cm. Los troncos supraaórticos se originan del lumen verdadero y no presentan disección. Tronco celíaco se origina desde el lumen falso y es de calibre normal. Arteria mesentérica superior se origina del lumen verdadero, no presenta disección ni estenosis. La arteria renal derecha, única se origina desde el lumen verdadero. Hay dos arterias renales izquierdas, una es del lumen verdadero y la otra del lumen falso, ambas con buen flujo. Arteria mesentérica inferior se origina desde el lumen falso. No hay evidencias de isquemia visceral. En cortes realizados a nivel de la pelvis llama la atención engrosamiento de las paredes visibles de la vejiga.
Impresión: Control de disección tipo B, dilatación respecto al estudio previo de el lumen aórtico a nivel del istmo alcanzando un diámetro máximo de 4.8 cm. Engrosamiento de las paredes de la vejiga, sugiero estudiar con ecografía pelviana.